Tomografía computada de tórax
Hallazgos: Artefacto de movimiento respiratorio que degrada la calidad de la imagen. Tráquea y bronquios principales permeables. No se identifica imagen de condensación ni nódulos sospechosos. Finas opacidades lineales subpleurales en lóbulos inferiores, posiblemente por decúbito. Superficies pleurales y pericardio sin alteraciones. Corazón aumentado de tamaño. Prótesis valvular mitral. Calcificación en arterias coronarias con.cambios post cirugía de revascularización miocárdica. Vasos mediastínicos de trayecto y calibre conservados. Ateromatosis calcificada aórtica y de vasos supraaórticos. No se aprecia linfonodos mediastínicos ni axilares aumentados de tamaño. Esqueleto torácico sin lesiones de aspecto agresivo. Pequeña hernia hiatal por deslizamiento. Alambres de esternotomía continuos. Clips quirúrgicos en mediastino
Impresión: Ateromatosis aortocoronaria y de vasos supraaórticos. Pequeña hernia hiatal.